Informe de TC de tórax

Descripción de hallazgos:
Examen técnicamente adecuado, con buena opacificación de la arteria pulmonar y sus ramas. No se observan defectos de llene en el árbol arterial pulmonar compatibles con trombos. Tronco de la arteria pulmonar de 21 mm de diámetro. Cámaras cardiacas de tamaño conservado, con relación VD/VI < 1. Grandes vasos mediastínicos sin alteraciones. No se observan linfonodos mediastínicos aumentados de tamaño. Superficies pleurales y pericardio sin alteraciones. Árbol traqueo-bronquial principal permeable. Pulmones adecuadamente insuflados, sin imágenes de condensación ni nódulos. Esqueleto torácico sin lesiones traumáticas ni de aspecto agresivo. Nódulo hipodenso de 4 mm en el lóbulo tiroideo derecho. Cambios postquirúrgicos de by pass gástrico con anastomosis gastro-yeyunal permeable, sin colecciones adyacentes. También se identifican leves cambios inflamatorios en el tejido celular subcutáneo en flanco derecho y región umbilical, esta última con leve enfisema subcutáneo, en relación a trayecto de trocares, esperables en contexto postquirúrgico reciente.

Impresión:
Examen sin evidencias de tromboembolismo pulmonar. Cambios postquirúrgicos de by pass gástrico reciente. Pequeño nódulo hipodenso tiroideo derecho.